Tomografía computada de tórax

Hallazgos:
Árbol tráqueo-bronquial principal permeable. Grandes vasos mediastínicos de trayecto y calibre normal. Pulmones bien insuflados, sin evidencias de condensación. Leve enfisema centrolobulillar biapical. Nódulo poligonal de 3 mm. en el segmento apical del lóbulo superior derecho. Pequeño nódulo calcificado de 3 mm. en el segmento medial del lóbulo medio. Fina banda atelectásica anterior derecha. No se observa derrame pleural. No se observa linfonodos mediastínicos aumentados de tamaño. Leve ateromatosis cálcica en arco áortico. Corazón de tamaño normal.

Impresión diagnóstica:
Pequeño nódulo pulmonar derecho, de aspecto benigno. Mínimo enfisema.